Informe de TC de tórax

Hallazgos:
Examen técnicamente adecuado, con buena opacificación de la arteria pulmonar y sus ramas. No se observan defectos de llene en el árbol arterial pulmonar compatibles con trombos. Tronco de la arteria pulmonar de 28 mm de diámetro. Cámaras cardiacas de tamaño conservado, con relación VD/VI < 1. Leve derrame pericárdico. Grandes vasos mediastínicos de trayecto y calibre normal. Placas ateromatosas calcificadas aórticas y de vasos supraaórticos. Adenopatías mediastínicas paratraqueales superior e inferior derechas, hiliares derechas y subcarinales, de hasta 20mm. Severo derrame pleural derecho loculado, con densidad líquida y presencia de moderado enfisema en su interior, de mayor cuantía que estudio previo, determina desplazamiento del mediastino hacia contralateral. Se asocia a engrosamiento pleural nodular y concéntrico, mayor hacia el aspecto basal anterior y en porción mediastínica. Persiste la masa perihiliar derecha, heterogénea con imágenes hipodensas centrales y bordes irregulares, que compromete principalmente el segmento posterior del lóbulo superior derecho y lóbulo medio, contacta el pericardio y las estructuras broncovasculares hiliares derechas, determinando disminución de calibre de los bronquios segmentarios adyacentes, estenosis y amputación de algunas ramas subsegmentarias de la arteria pulmonar y de las venas pulmonares derechas. Impresiona haber aumentado el engrosamiento septal en el lóbulo superior derecho , compatible con linfangitis carcinomatosa. El resto del estudio no muestra cambios significativos para consignar.

Impresión:
Examen sin evidencias de tromboembolismo pulmonar. Severo derrame pleural derecho loculado, que determina desplazamiento del mediastino hacia contralateral. Neoplasia pulmonar derecha con compromiso pleural, linfático y signos de linfangitis carcinomatosa que impresionan de mayor cuantía que en estudio previo. Resto del estudio sin cambios significativos.